Descripción de hallazgos: Artefacto de movimiento respiratorio y adquisición en espiración. Severo ascenso diafragmático derecho y severa distensión de la cámara gástrica, con gas y contenido alimentario. Árbol traqueo-bronquial principal con secreciones mucosas en la tráquea. Engrosamiento parietal difuso de tráquea y bronquios principales. Atelectasias centrales derechas de gran parte del pulmón izquierdo. Superficies pleurales y pericardio sin alteraciones. Corazón de tamaño normal. Grandes vasos mediastínicos de trayecto y calibre normales. No se observa linfonodos mediastínicos aumentados de tamaño. Alteración difusa de la densidad y morfología ósea, con deformidad y lesiones osteolíticas en los cuerpos vertebrales, que impresiona en contexto de enfermedad de base. Reservorio en región pectoral derecha con catéter con extremo distal en aurícula derecha.
Impresión: Ascenso diafragmático izquierdo y atelectasia bilaterales, mayores a izquierda. Engrosamiento difuso de las paredes de la tráquea y bronquios principales.